TC de tórax

Antecedentes:
Quistes pulmonares. No se cuenta con exámenes previos.

Descripción de hallazgos:
Vía aérea principal permeable. No se observa focos de condensación ni nódulos pulmonares sospechosos. Imágenes quísticas pulmonares bilaterales de distribución centrolobulillar, con predominio en los lóbulos superiores, de pared imperceptible y con una fina arteria centrolobulillar en su interior, compatibles con enfisema. No se observa derrame pleural. Superficie pleural lisa. Grandes vasos mediastínicos de calibre conservado. Corazón de tamaño normal. No se observa derrame pericárdico. Calcificaciones en arterias coronarias. Linfonodos mediastínicos de tamaño normal. Pequeña hernia hiatal por deslizamiento. No se visualiza la glándula tiroides. Esqueleto torácico sin lesiones infiltrativas.

Impresión diagnóstica:
Moderado enfisema pulmonar. Ateromatosis coronaria. Pequeña hernia hiatal.